Tomografía computada de tórax

Descripción de hallazgos:
El tronco de la arteria pulmonar se observa contrastado de forma satisfactoria y de diámetro conservado, permeables, sin defectos de llene sugerentes de trombosis. Aorta permeable y de calibre conservado. Corazón de tamaño normal, con adecuada relación VD/VI. No se identifican linfonodos mediastínicos, hiliares ni axilares aumentados de tamaño. No observo derrame pleural ni pericárdico. Tráquea y bronquios principales permeables. No se identifican focos de condensación ni nódulos pulmonares de carácter sospechoso. Mínimo enfisema pulmonar centrolobulillar. No se observan lesiones óseas traumáticas ni infiltrativas. La lesión bien definida, de densidad adiposa en relación al músculo bíceps izquierdo, se observa de similar tamaño, sin cambios. Nódulos tiroideos bilaterales, con calcificaciones periféricas a derecha, sin cambios. Pequeña hernia hiatal por deslizamiento.

Impresión:
Examen sin hallazgos sugerentes de tromboembolismo pulmonar. Nódulos tiroideos bilaterales. Lesión de estirpe lipomatosa en hombro izquierdo, sin cambios.